INFORME DE TC DE TÓRAX

HALLAZGOS:
Árbol traqueo-bronquial principal permeable. Pulmones sin imágenes de condensación ni nódulos mayores de 4 mm. Superficies pleurales y el pericardio sin alteraciones. Corazón de tamaño normal. Grandes vasos mediastínicos del trayecto y calibre normales. Ateromatosis aórtica. No se observa linfonodos mediastínicos aumentado de tamaño. Esqueleto torácico sin lesiones traumáticas ni destructivas. Espondilosis dorsal multisegmentaria. Reservorio de quimioterapia en tercio superior del hemitórax derecho con extremo distal en aurícula derecha. Nódulo hipodenso en el istmo tiroideo de 11 mm. Otro pequeño nódulo parcialmente calcificado en el lóbulo derecho.

IMPRESIÓN DIAGNÓSTICA:
Examen sin signos de diseminación intratorácica. Ateromatosis aórtica. Nódulos tiroideos.